Tomografía computada de tórax

Descripción de hallazgos:
Se logra adecuado contraste a nivel de arteria pulmonar y ramas segmentarias. Se observan defectos de llene compatibles con trombos en segmento medial del LM, tronco interlobar, rama segmentarias para segmentos basales medial, lateral, anterior y posterior del LID. A izquierda se observa compromiso en rama para el segmento lingular superior y segmento basal posterior de LII. Arteria pulmonar a nivel de la bifurcación de calibre normal, mide 28 mm de diámetro. Cámaras cardiacas con relación VD/VI mayor a 1, sin desviación del septo. Árbol tráqueo-bronquial principal permeable. Grandes vasos mediastínicos de trayecto y calibre normal. Pulmones bien insuflados, sin imágenes de condensación. Pequeñas bandas atelectásicas subsegmentarias No se observa derrame pleural. No se observa linfonodos mediastínicos aumentados de tamaño.

Impresión:
Tromboembolismo pulmonar lobar a derecha y segmentario a izquierda con signos de sobrecarga ventricular derecha.